Hallazgos: Árbol traqueo-bronquial principal permeable. No se identifican imágenes de condensación. Tenue opacidad en vidrio esmerilado subpleural que compromete el aspecto posterior y regiones no dependientes de ambos lóbulos inferiores, con compromiso menor al 20% del parénquima pulmonar. No se observa panal ni bronquiectasias. Pequeños nódulos sólidos de 4 mm en segmento basal posterior y superior del lóbulo inferior derecho, ambos de morfología poligonal (imagen 234 y 129 respectivamente) y otro adosado a la cisura menor de 5 mm (imagen 119), con respecto el aspecto de linfonodos intrapulmonares. Superficies pleurales y pericardio sin alteraciones. Corazón de tamaño normal. Grandes vasos mediastínicos de calibre y trayecto conservados. No se identifican linfonodos mediastínicos aumentado de tamaño. Esqueleto torácico sin lesiones óseas traumáticas ni destructivas.
Impresión: Incipiente enfermedad pulmonar intersticial difusa, posiblemente en contexto de enfermedad de base.